Tomografía computada de tórax

Descripción de hallazgos:
Árbol tráqueo - bronquial principal permeable. No se observa focos de condensación. El nódulo descrito en língula ya no es evidente. Nódulo en el segmento basal lateral basal del lóbulo inferior de 9 mm (imagen 292), presente en estudio previo, sin cambios. No se observa otros nódulos mayores a 4 mm. Corazón de tamaño conservado. Grandes vasos mediastínicos de trayecto y calibre conservado. Ateromatosis aórtica, de vasos supraaórticos y coronaria. No se observan linfonodos mediastínicos mayores a 10 mm, algunos calcificados. Reservorio de quimioterapia en la región pectoral derecha, cuyo extremo distal se ubica en la vena cava superior. No se observa lesiones óseas traumáticas ni destructivas del esqueleto torácico. Pequeña hernia hiatal por deslizamiento.

Impresión:
Resolución de la opacidad nodular de la língula. Nódulo basal derecho, sin cambios respecto a estudio previo. Pequeña hernia hiatal. Ateromatosis aórtica, de vasos supraaórticos y coronarios.